Tomografía computada de tórax

Hallazgos:
Arbol tráqueo bronquial principal permeable. Pulmones adecuadamente insuflados, sin imágenes de condensación ni nódulos. Atelectasia subsegmentaria en ambos lóbulos inferiores, probablemente por decúbito. Superficies pleurales sin alteraciones. Mínima cantidad de líquido pericárdico en relación al ápex. Corazón de tamaño normal. Grandes vasos mediastínicos de trayecto y calibre normales. No se observan linfonodos mediastínicos aumentados de tamaño. Esqueleto torácico sin alteraciones.

Impresión:
Examen sin hallazgos significativos.